TC de tórax
Hallazgos: Ha disminuido la cantidad de derrame pleural izquierdo, con mayor expansión del lóbulo inferior ipsilateral y disminución del engrosamiento septal y peribronquial. Por otro lado el derrame pleural derecho se observa de mayor magnitud, con mayor compromiso atelectásico de los segmentos posteriores del lóbulo inferior. Ha desaparecido el derrame pericárdico y el neumotórax residual izquierdo. Adenopatías de menor número y tamaño que en el examen previo. Grandes vasos mediastínicos y corazón sin cambios. Catéter venoso subclavio izquierdo con extremo distal en vena cava superior. Nódulo tiroídeo izquierdo